Tomografía computada de tórax

Hallazgos:
Árbol tráqueo-bronquial principal permeable. En el mediastino medio se identifica un conglomerado de adenopatías, que confluyen conformando una masa centrada en el espacio paratraqueal inferior derecho, que se extiende hacia el segmento caudal del espacio paratraqueal inferior y parcialmente al hilio ipsilateral, desviando el contorno mediastínico hacia el segmento apical del LSD, de convexidad derecha. Mide 2,7 por 2,5 cm en el eje axial. Esta masa presenta densidad heterogénea que realza con el medio de contraste, de bordes parcialmente definidos y contacta con el tronco braquiocefálico y la porción mediastínica de la arteria subclavia derecha sin un claro plano de clivaje, sin embargo, mantiene un fino plano adiposo de separación con el arco aórtico. La lesión además contacta y disminuye de calibre en forma aguzada el segmento distal de ambos troncos venosos braquicefálicos y la porción cefálica de la vena cava superior, sin circulación colateral asociada. Se observa otra imagen de aspecto sólido de bordes mal definidos, lobulados, que realza levemente con el contraste en el segmento VII cervical, mediales al origen del tronco braquiocefálico izquierdo, sugerente de adenopatías. El resto de los grandes vasos mediastínicos son de trayecto y calibre normal. Nódulos pulmonares sólidos redondeados, bien delimitados, de 5 mm, uno ubicado en el segmento lateral del LM (imagen140) y el otro en el segmento basal lateral izquierdo (imagen 156). No se observa derrame pleural ni pericárdico Corazón de tamaño normal. No se observan lesiones óseas torácicas traumáticas ni destructivas.

Impresión:
Masa mediastínica paratraqueal derecha con aspecto de un conglomerado de adenopatías. Adenopatías en el segmento VII cervical. Pequeños nódulos pulmonares de naturaleza indeterminada.